Hallazgos:
Artefacto de movimiento respiratorio, lo que limita el estudio. Vía aérea principal permeable. No se identifica focos categóricos de condensación. Leve derrame pleural bilateral, mayor a derecha. Corazón aumentado de tamaño. Ateromatosis de vasos coronarios. No se observa derrame pericárdico. Grandes vasos mediastínicos permeables. Ateromatosis aórtica y de vasos supraaórticos, con algunas placas ulceradas. Leve dilatación del tronco de la arteria pulmonar de hasta 32 mm. No se observan linfonodos mayores de 10 mm. Esqueleto torácico sin lesiones traumáticas ni destructivas.

Impresión:
Derrame pleural bilateral leve, mayor a derecha. Cardiomegalia leve. Leve dilatación del tronco de la arteria pulmonar. Ateromatosis aortocoronaria y de vasos supraaórticos.